INFORME DE TC DE TÓRAX

DESCRIPCIÓN DE HALLAZGOS:
Árbol tráqueo-bronquial principal permeable. Pulmones bien insuflados, sin imágenes de condensación ni nódulos. No se observa derrame pleural. Grandes vasos mediastínicos de trayecto y calibre normal. Linfonodos axilares y retropectorales discretamente aumentados de tamaño (hasta 12 mm) ) Linfonodo hiliar derecho aumentado de tamaño (14 mm) e hiliares izquierdos (8 mm). Corazón de tamaño normal.

IMPRESIÓN:
Adenopatías axilares, retropectorales e hiliares bilaterales.